Tomografía computada de tórax

Descripción de hallazgos:
Vía aérea central permeable con algunas secreciones en el lumen de la tráquea. Fenómenos atelectásicos en los lóbulos inferiores. Derrame pleural laminar bilateral. No se observa neumotórax. Aorta ascendente aumentada de calibre de hasta 46 mm. Algunas placas parietales aórticas calcificadas. Tronco de la arteria pulmonar mide 34 mm. Corazón de tamaño conservado. Leve cantidad de líquido pericárdico. Linfonodos mediastínicos de tamaño normal. Catéter venoso yugular derecho con extremo en vena cava superior.

Impresión diagnóstica:
Derrame pleural laminar bilateral. Fenómenos atelectásicos en los lóbulos inferiores. Dilatación de aorta ascendente. Ateromatosis cálcica aórtica. Aumento de calibre del tronco de la arteria pulmonar.